Tomografía computada de tórax

Hallazgos:
Examen técnicamente adecuado, con buena opacificación de la arteria pulmonar y sus ramas. No se observan defectos de llene en el árbol arterial pulmonar compatibles con trombos. Tronco de la arteria pulmonar de 24 mm de diámetro. Cámaras cardiacas de tamaño conservado, con relación VD/VI < 1. No se observa derrame pericárdico Grandes vasos mediastínicos sin alteraciones. No se observan linfonodos mediastínicos aumentados de tamaño. No se observa derrame pleural ni neumotórax. Árbol traqueo-bronquial principal permeable. Opacidades reticulares subpleurales bibasales, sugerentes de hipoinsuflación pulmonar. No se observan imágenes de condensación ni nódulos mayores 5 mm Persisten las múltiples lesiones escleróticas de aspecto agresivo en cuerpos vertebrales de la columna cervical, dorsal y lumbar, con fracturas y hundimiento de las plataformas articulares de algunos cuerpos vertebrales. Fracturas antiguas de los arcos costales cuarto, quinto y sexto derechos y de la clavícula derecha, sin cambios significativos Incurvación escoliótica de convexidad derecha de la columna torácica. Lesión focal hipodensa en el lóbulo hepático izquierdo.

Impresión:
Examen sin evidencias de tromboembolismo pulmonar. Múltiples lesiones óseas líticas en cuerpos vertebrales de aspecto agresivo, considerar metástasis Fracturas costales y clavicular derechas, de aspecto secuelar.